Tomografía computada de tórax

Hallazgos:
Vía aérea central permeable. Pequeña imagen nodular de 2 mm en la pared lateral de la tráquea superior, que podría corresponder a secreción mucosa. Bronquiolectasia cilíndrica aislada en el segmento apical de lóbulo superior derecho. Nódulo sólido de 5 mm en el segmento apical y un nódulo sólido subpleural de 3 mm en el segmento posterior de lóbulo superior derecho (imagen 65 y 107, respectivamente). Atelectasia del segmento basal posterior del lóbulo inferior a derecha. No se identifica imágenes de condensación. Leve derrame pleural derecho asociado a engrosamiento pleural difuso (5,8 mm de espesor), sin variaciones significativas con respecto a TC de abdomen y pelvis de 29/10/2019. No se observa derrame pleural izquierdo. Grandes vasos mediastínicos de calibre y trayecto conservados. Corazón de tamaño normal. No se observa derrame pericárdico. Pequeñas adenopatías intercostales inferiores, paracardíaca, retrocrural y en cadena mamaria interna a derecha de hasta 9 mm. Esqueleto sin lesiones infiltrativas. Pequeña hernia hiatal. Adenopatía intercavo-aórtica de 20 mm.

Impresión diagnóstica:
Leve derrame pleural derecho asociado a engrosamiento pleural difuso, sin cambios significativos. Adenopatías intercostales, mamarias internas, paracardiaca y retrocrural a derecha e intercavo-aórtica. Atelectasia basal derecha. Pequeños nódulos pulmonares derechos, de naturaleza indeterminada.